TC de tórax

Hallazgos:
Examen técnicamente adecuado, con buena opacificación de la arteria pulmonar y sus ramas. No se observan defectos de llenado en el árbol arterial compatibles con trombos. Tronco arteria pulmonar de calibre normal, mide 20 mm a nivel de la bifurcación. Cámaras cardíacas de tamaño normal, sin desviación del septo y con una relación VD/VI menor a 1. No se identifica derrame pericárdico. Restantes grandes vasos mediastínicos de calibre trayecto normales. Leve ateromatosis cálcica aórtica. Superficies pleurales sin alteraciones. No se observa derrame pleural. No se identifican linfonodos mediastínicos ni hiliares aumentadas de tamaño. Árbol traqueobronquial principal permeable. Leve engrosamiento bronquial difuso, mayor en las bases, sin cambios. Mayor densidad y similar extensión de las opacidades en vidrio esmerilado y condensaciones bilaterales, parcheadas, de predominio periférico, asociados a bandas parenquimatosas bibasales. Esqueleto torácico sin lesiones de aspecto agresivo. Cambios degenerativos de columna dorsal.

Impresión diagnóstica:
Examen sin evidencia de tromboembolismo pulmonar. Neumonía multifocal , con similar extensión y mayor densidad de las opacidades conocidas. Resto del examen sin cambios significativos.